TC de tórax
Hallazgos: Árbol traqueo bronquial principal permeable. Se observa extenso foco de condensación lobar del LID, y otros focos en vidrio esmerilado con en lóbulo medio, LSD y LII. No se observa nódulos pulmonares mayores de 3 mm. No se demuestra derrame pleural significativo. Superficies pleurales y pericárdicas sin alteraciones. Corazón de tamaño normal. Grandes vasos mediastínicos de trayecto y calibre normales. Calcificaciones parietales en la aorta. Adenopatías paratraqueales y subcarinales. Esqueleto torácico sin lesiones. Nodulo suprarenal derecho de 20 mm, con densidad de 15 UH aprox.
Impresión diagnóstica: Compatible con neumonia multifocal, con mayor compromiso del LID. Ateromatosis aórtica. Nódulo suprarenal derecho, que se sugiere caracterizar dirigidamente.